Descripción de hallazgos:
Árbol traqueo-bronquial principal permeable. Pulmones adecuadamente insuflados. No se observan focos de condensación. Pequeños nódulos de hasta 3 mm de diámetro en el segmento superior del lóbulo inferior izquierdo (imagen 267 y 240), ambos de aspecto indeterminado. Atelectasia subsegmentaria basal posterior derecha. Bandas atelectásicas en lóbulo medio, y ambos lóbulos inferiores. Moderado derrame pleural derecho. Superficies pleurales y pericardio sin alteraciones. Corazón aumentado de tamaño. Grandes vasos mediastínicos de calibre y trayecto conservados. Ateromatosis aortocoronaria. No se observan linfonodos mediastínicos aumentados de tamaño. Esqueleto torácico sin lesiones.

Impresión:
Moderado derrame pleural derecho. Cardiomegalia. Ateromatosis aortocoronaria.